TOMOGRAFÍA COMPUTADA DE TÓRAX
HALLAZGOS: Tráquea y bronquios principales permeables. No se observan masas ni nódulos pulmonares, tampoco signos de enfermedad pulmonar intersticial. En el mediastino no hay evidentes adenopatías. Estructuras vasculares mediastínicas de calibre normal. Corazón de tamaño normal, no hay alteraciones pericárdicas. Esófago torácico de características normales. Persisten numerosas lesiones óseas escleróticas en cuerpos vertebrales dorsales, sin variación significativa respecto a estudio previo.
IMPRESIÓN DIAGNÓSTICA: Sin variación significativa respecto a control previo.